INFORME DE TC DE TÓRAX

DESCRIPCIÓN DE HALLAZGOS:
Árbol traqueo bronquial principal permeable. No observo focos de condensación. Nódulo de 4 mm paracisural izquierdo (imagen 146) y nódulo en el segmento apical del lóbulo inferior izquierdo de 3 mm (imagen 156). Finas bandas atelectásicas subsegmentarias bibasales. No observo derrame pleural. Corazón de tamaño normal. No observo derrame pericárdico. Grandes vasos mediastínicos de calibre y trayecto conservado. No observo linfonodos mediastínicos aumentados de tamaño. Esqueleto torácico sin lesiones traumáticas ni infiltrativas evidentes.

IMPRESIÓN:
Nódulos pulmonares izquierdos, con aspecto de linfonodos intrapulmonares.